Descripción de hallazgos:
Tráquea y bronquios principales permeables. No se identifican imágenes de condensación. Nódulo calcificado de 2 mm en el segmento apicoposterior del LSI. No se observan nódulos pulmonares de aspecto sospechoso. Superficies pleurales sin lesiones. Corazón de tamaño normal. No se identifica derrame pericárdico. Grandes vasos mediastínicos de trayecto y calibre conservado, con placas de ateroma calcificadas en el arco aórtico y en vasos supraaórticos. No se observan linfonodos mediastínicos aumentados de tamaño. Esqueleto torácico sin lesiones de aspecto agresivo. Hemangiomas vertebrales en los cuerpos vertebrales de T7 y T11. Pequeña hernia hiatal por deslizamiento.

Impresión diagnóstica:
Examen negativo para diseminación torácica. Ateromatosis aórtica y de vasos supraaórticos. . Pequeña hernia hiatal.